TC DE TÓRAX

DESCRIPCIÓN DE HALLAZGOS:
Leve disminución del derrame pleural izquierdo. Significativa disminución del derrame derecho. Ha disminuido la condensación en el lóbulo inferior izquierdo asociada al derrame y regresado la condensación del lobulo superior izquierdo. Condensación en el segmento posterior y lateral del LID No se observa neumotórax. Grandes vasos de configuración y calibre conservado. Corazón de tamaño normal. Linfonodos mediastínicos sin alteraciones. Fracturas costales izquierdas.